Tomografía computada de tórax
Hallazgos: Examen técnicamente adecuado, con buena opacificación de la arteria pulmonar y sus ramas. No se observan defectos de llene en el árbol arterial pulmonar que sugieran trombos. Tronco de la arteria pulmonar de 27 mm de diámetro. Cámaras cardiacas de tamaño conservado, con relación VD/VI < 1. Grandes vasos mediastínicos de calibre normal y algo elongados. Leve ateromatosis aórtica y de troncos supraaórticos. Pequeñas calcificaciones en el plano valvular aórtico. No se observan linfonodos mediastínicos aumentados de tamaño. Superficies pleurales y pericardio sin alteraciones. No se observa derrame pleural. Árbol traqueo-bronquial principal permeable. Pulmones sin imágenes de condensación ni nódulos sospechosos, con tenue patrón de atenuación en mosaico bilateral. Algunos escasos pequeños nódulos pulmonares bilaterales calcificados, de aspecto benigno. Esqueleto torácico sin lesiones destructivas ni infiltrativas evidentes. Espondilosis dorsal multisegmentaria Imagen quística renal derecha de 15 mm.
Impresión: Examen sin evidencias de tromboembolismo pulmonar. Leve ateromatosis aórtica y de troncos supraaórticos. Calcificación valvular aórtica. Tenue patrón atenuación en mosaico bilateral, que puede estar en contexto de enfermedad de la vía aérea pequeña, entre otras posibilidades.